Tomografía computada de tórax
Hallazgos: Arbol tráqueo bronquial principal permeable. No se observan focos de condensación ni nódulos de aspecto sospechoso. Varios nódulos pulmonares bilaterales pulmonares y subpleurales todos menores de 4 mm. sin cambios respecto a examen previo. Cámaras cardíacas de tamaño normal. Los vasos mediastínicos de calibre normal, permeables. Algunas placas ateromatosas cálcicas marginales del arco aórtico. No se observan linfonodos mediastínicos aumentados de tamaño. No se identifica derrame pleural ni pericárdico. Aplastamiento vertebral de L1.
Impresión: Pequeños nódulos pulmonares sin cambios respecto a estudio previo. Aplastamiento de cuerpo vertebral de L1.